Hallazgos:
Arbol tráqueo bronquial de paredes engrosadas en forma difusa. Bronquiectasias cilíndricas y varicosas, de predominio en lóbulos inferiores, principalmente a derecha. Secreciones en la tráquea distal y bronquios principales. En los bronquios lobares y segmentarios derechos se observan varios tapones mucosos. Opacidades en vidrio esmerilado rodeando a los tapones mucosos y una pequeña condensación peribronquiolar en los segmentos basal posterior y lateral de lóbulo inferior derecho. En el lóbulo inferior izquierdo se observan varias imágenes nodulares centrolobulillares y patrón en árbol en brote. Leve cantidad de enfisema centrolobulillar y paraseptal, de predominio apical. Algunas bulas, la mayor de 42mm en la región apical derecha. Bandas lineales atelectásicas en ambos lóbulos superiores, de aspecto cicatricial. Nódulos pulmonares múltiples bilaterales, con calcificaciones centrales de aspecto benigno. El mayor de ellos mide 10mm a derecha y 20mm a izquierda. No se identifican nódulos de aspecto sospechosos evidentes. No se observa derrame pleural. Leve derrame pericárdico. Cavidades cardiacas de tamaño dentro de límites normales. Vasos mediastínicos de calibre normal con múltiples placas ateromatosas cálcicas aórticas. Linfonodos mediastínicos de tamaño normal.

Impresión:
Bronquiectasias bilaterales probablemente secuelares asociadas a cicatrices pulmonares, con signos sugerentes de sobreinfección aguda caracterizadas por tapones mucosos, árbol en brote y pequeños focos de relleno alveolar mal definidos en base izquierda. Leve enfisema centrolobulillar y paraseptal. Leve derrame pericárdico. Ateromatosis aórtica.